Tomografía computada de tórax
Descripción de hallazgos: Árbol traqueo-bronquial principal permeable. En los segmentos superior y basales del lóbulo inferior derecho se identifica bronquiectasias por tracción y panalización de predominio basal, con áreas focales de vidrio esmerilado, circunscrita por focos de condensación, asociado a pequeños nódulos satélite en el resto del lóbulo. En el segmento superior del lóbulo inferior derecho foco de condensación, presenta centro heterogéneo, de aspecto necrótico. Estos hallazgos son similares respecto a examen de diciembre y el foco condensación ya estaba presente en cortes de las bases pulmonares de resonancia de hígado de febrero de 2017. Foco de vidrio esmerilado periférico en el segmento basal posterior del lóbulo inferior izquierdo de aproximadamente 36 mm y pequeños focos de condensación nodulares peribroncovasculares en el lóbulo inferior izquierdo, destacando uno de 25 mm en el segmento basal anteromedial, que han aumentado de tamaño y número respecto a examen de diciembre. Engrosamiento pleuropulmonar en el ápice derecho asociado a bronquiolectasias, similar a estudio de 2011, y nódulos centrolobulillares adyacentes. Reticulaciones subpleurales en todos los lóbulos, asociado a escasas bronquiolectasias por tracción, de discreta mayor cuantía que en scanner de 2011. No se observa derrame pleural. Superficie pleural lisa. Pericardio sin alteraciones. Corazón de tamaño normal. Grandes vasos mediastínicos de trayecto y calibre normales. Arterias pulmonares y principales ramas permeables. Adenopatías hiliares derechas de hasta 8 mm y subcarinales hasta 12 mm, de mayor tamaño respecto a 2011. Espondilosis dorsal. Fracturas óseas de arcos costales anteriores bilaterales y de arco posterior y cuello de posteriores derechas. No se observa lesiones óseas líticas.
Impresión: Foco de condensación en lóbulo inferior derecho, de larga evolución, de similares características respecto a diciembre de 2017, con aparición de nuevos focos de condensación y vidrio esmerilado en LII, que pueden ser de origen neoplásico. Signos de enfermedad intersticial con algunos elementos de fibrosis, con mayor compromiso fibrosante del lóbulo inferior derecho. Adenopatías hiliares derechas y subcarinales de leve mayor tamaño.